TC de tórax
Hallazgos: Pulmones hipoinsuflados. Secreciones en traquea y bronquios principales. Atelectasia del segmento medial del lóbulo medio y atelectasia parcial de ambos lóbulos inferiores. Leve derrame pleural bilateral. Corazón levemente aumentado de tamaño. Pericardio sin alteraciones. Grandes vasos mediastínicos de calibre conservado, permeables. El tronco de la arteria pulmonar mide 29 mm. Hernia hiatal, con fondo gástrico intratorácico. Placas de ateroma calcificado en aorta torácica. No se identifican linfonodos mediastínicos aumentados de tamaño. Irregularidad de la plataforma superior del cuerpo vertebral de L1, levemente deprimida.
Impresión diagnóstica: Leve derrame pleural bilateral. Atelectasias basales. Leve cardiomegalia. Ateroesclerosis aórtica. Hernia hiatal por deslizamiento.